Tomografía computada de tórax
Antecedentes: Tumor pancreático, etapificación.
Hallazgos: Vía aérea principal permeable. No se observa focos de condensación ni nódulos pulmonares de carácter sospechoso. No se observa derrame pleural. Grandes vasos mediastínicos permeables y de calibre normal. Corazón de tamaño normal. No se observa derrame pericárdico, tampoco adenopatías. No se observa lesiones óseas destructivas. Enfermedad poliquística hepatorrenal, ya descrita en examen previo.
Impresión: Sin evidencias de diseminación torácica.